Informe de TC de tórax
Hallazgos: Examen técnicamente adecuado, con buena opacificación de la arteria pulmonar y sus ramas. No se observa defectos de llene compatibles con trombos en la circulación arterial pulmonar. Tronco de la arteria pulmonar de 21 mm de diámetro. Cámaras cardiacas de tamaño conservado, con relación VD/VI < 1. Grandes vasos mediastínicos sin alteraciones. No se identifica linfonodos mediastínicos aumentados de tamaño. Superficies pleurales y pericardio sin alteraciones. Vía aérea principal permeable. Atelectasias subsegmentarias bibasales. No se observa focos de condensación ni nódulos pulmonares mayores de 6 mm. Esqueleto torácico sin lesiones infiltrativas.
Impresión diagnóstica: Examen sin evidencia de tromboembolismo pulmonar.